TC de tórax
Hallazgos: Tráquea y bronquios principales permeables. Bandas de aspecto atelectásico a nivel de la língula. No observo nódulos sospechosos. El pequeño nódulo previamente descrito en lóbulo inferior derecho no ha variado. En el mediastino no observo adenopatías, ascenso gástrico retroesternal de características conservadas. Corazón aumentado de tamaño en forma global. No hay derrame pleural ni pericárdico. Mínimo enfisema pulmonar.
Impresión: Estudio sin evidencias de diseminación torácica actuales.